Tomografía computada de tórax
Descripción de hallazgos: Vía aérea principal permeable. Leve engrosamiento bronquial difuso. No se observan imágenes de condensación ni nódulos sospechosos. Algunas imágenes aisladas de enfisema pulmonar centrolobulillar. Pericardio sin alteraciones. No se observa derrame pleural. Corazón de tamaño normal. Escasas calcificaciones en el plano del anillo aórtico. Grandes vasos mediastínicos de calibre y trayecto normales. Placas ateromatosas en arco de la aorta y porción descendente, destacando algunas placas hipodensas de superficie irregular y aspecto polipoideo en aorta descendente torácica. También se identifica una placa hipodensa en el origen de la arteria subclavia izquierda, sin determinar estenosis significativa. Adenopatía paratraqueal inferior izquierda, de 10 mm. Pequeña lesión esclerótica en el arco posterior de la décima costilla izquierda, de aspecto no agresivo, pudiendo corresponder a un foco de enostosis. Reservorio de quimioterapia en región pectoral izquierda, con extremo distal del catéter en vena cava superior.
Impresión diagnóstica: Adenopatía paratraqueal inferior izquierda, inespecífica. Leve enfisema pulmonar. Ateromatosis aórtica y de vasos supraaórticos.